TC de tórax

Hallazgos:
Examen técnicamente adecuado, con buena opacificación de la arteria pulmonar y sus ramas. Se identifican defecto de llene central en la arteria segmentaria anterior del lóbulo superior derecho sugerente de TEP agudo. No se observan otros defectos de llene en el árbol arterial pulmonar compatibles con trombos. Tronco de la arteria pulmonar de 28 mm de diámetro. Cámaras cardiacas de tamaño conservado, con relación VD/VI < 1. Grandes vasos mediastínicos de calibre y trayecto normales. No se observan linfonodos mediastínicos aumentados de tamaño. No se identifica derrame pleural. Pericardio fino. Árbol traqueo-bronquial principal permeable. Pulmones con opacidades parcheadas en vidrio esmerilado, bilaterales de predominio periférico y en los lóbulos inferiores. Asociada a atelectasias lineales y leve retículo subpleural en ambos lóbulos inferiores. No se identifican nódulos pulmonares mayores de 5 mm de diámetro. Esqueleto torácico sin lesiones traumáticas ni destructivas evidentes. en la porción visible del abdomen destaca visualización parcial de lesión quística aparentemente simple de 28 mm de diámetro en el riñón izquierdo.

Impresión diagnóstica:
Tromboembolismo pulmonar agudo de la arteria segmentaria anterior del lóbulo superior derecho, sin signos de sobrecarga ventricular. Neumonía multifocal con patrón altamente sugerente de neumopatía por CoVID 19. Lesión quística renal izquierda parcialmente visualizada.